HALLAZGOS: Árbol traquebronquial principal permeable. El nódulo sólido del segmento superior del LID no presenta cambios desde 2014 (imagen 85). El nódulo en vidrio esmerilado en el segmento medial del LM de 5 mm no ha variado (imagen 89). Hay otros pequeños nódulos subpleurales menores a 3 mm, ya presentes previamente, sin cambios. No observo aparición de nuevos nódulos. No observo engrosamiento ni derrame pleural. Corazón de tamaño normal. Grandes vasos mediastínicos de calibre y trayecto normales, permeables. El pequeño vaso mediastínico subaórtico de 2 mm persiste sin cambios. No observo linfonodos mediastínicos o hiliares aumentados de tamaño. Reservorio de quimioterapia en pared torácica izquierda, con extremo distal en vena cava superior. Esqueleto torácico sin evidencia de lesiones traumáticas ni destructivas.
IMPRESIÓN: Examen sin cambios significativos respecto a estudios previos.